TC de tórax
Descripción de hallazgos: Tráquea y bronquios principales permeables. No se observa focos de condensación. Nódulo solido de 4 mm en el segmento apicoposterior del LSI (Imagen 45). Nódulos calcificados en el pulmón izquierdo, benignos. Superficie pleural y pericárdica sin alteraciones. Corazón de tamaño normal. Calcificaciones en arterias coronarias. Grandes vasos mediastínicos de calibre y trayecto normales. Ateromatosis aortica calcificada. No se identifica linfonodos mediastínicos ni hiliares mayores de 10 mm. Linfonodos subaórticos e hiliares izquierdos calcificados. Espondilosis dorsal. No se observa lesiones óseas destructivas. Nódulo hipodenso tiroideo izquierdo de 8 mm.
Impresión: Pequeño nódulo pulmonar sólido del lóbulo superior izquierdo, inespecífico. Ateromatosis aortocoronaria. Nódulo tiroideo izquierdo.